TOMOGRAFÍA COMPUTADA DE TÓRAX

HALLAZGOS:
Examen técnicamente adecuado, con buena opacificación de la arteria pulmonar y sus ramas. Defectos de llene multisegmentarios compatibles con trombos crónicos en rama para el segmento medial del lóbulo medio, língula, segmento basal lateral y basal posterior del LID. La mayoría de los defectos de llene visibles se observan periféricos y de alta densidad. Algunos de baja densidad y centrales impresionan corresponder a trombos recientes Dilatación de arterias bronquiales de hasta 5 mm, bilateral. Tronco de la arteria pulmonar de 27 mm. de diámetro. Cámaras cardiacas de tamaño conservado, con relación VD/VI < 1. Grandes vasos mediastínicos de calibre y trayecto normales. Superficies pleurales y pericardio sin alteraciones. Árbol traqueo-bronquial permeable. No se observan imágenes de condensación ni nódulos mayores de 4 mm. Esqueleto torácico sin lesiones.

IMPRESIÓN:
Hallazgos compatibles con tromboembolismo pulmonar crónico y agudo sobreagregado. No se observan signos de sobrecarga ventricular derecha.